TC de tórax

Hallazgos:
Examen técnicamente adecuado con una correcta opacificación de la arteria pulmonar y sus ramas principales. En relación a las ramas para los segmentos anterior, superior y posterior del LSD se identifican defectos de llene endoluminales de disposición central, los cuales distienden el vaso, compatible con trombo agudo. El tronco de la arteria pulmonar mide 27 mm. Cámaras cardíacas de tamaño aumentado con relación VD/VI igual a uno. El resto de los grandes vasos mediastínicos de trayecto y calibre conservado. Arbol traqueo-bronquial principal permeable. En el lóbulo medio y a nivel de la língula se opacidades lineales, compatibles con atelectasias subsegmentarias. En el lóbulo inferior derecho se identifica banda intraparenquimatosa en algunos cortes mal definida, la cual presenta una disposición en sentido latero-medial y céfalo-caudal en cuyo extremo de contacto con la pleura, presenta una ocupación del espacio aéreo nodular con densidad de partes blandas de 19 mm con centro de menor densidad y límites parcialmente definidos. En el segmento basal anterior del lóbulo inferior izquierdo se identifica una lesión de base pleural y de contornos mal definidos, rodeado de un halo en vidrio esmerilado. Derrame pericárdico leve, con un bolsillo ántero-lateral derecho de hasta 10 mm. No se observan linfonodos mayores a 10 mm. Linfonodos hiliares derechos aumentados de tamaño. No se identifican lesiones óseas destructivas.

Impresión diagnóstica:
Signos tomográficos de tromboembolismo pulmonar agudo de las ramas segmentarias del lóbulo superior derecho, con signos sugerentes de sobrecarga de cavidades derechas. Foco de condensación basal derecho sospechoso de un infarto. Nódulo en el lóbulo inferior derecho, que si bien pudiera corresponder a un infarto, se sugiere controlar, dada la presencia de adenopatías hiliares